TC de tórax
Hallazgos: Grandes vasos mediastínicos de calibre conservado. Masa redondeada de 31 mm peribroncovascular, en el segmento ápicoposterior de LS izquierdo, con necrosis y pequeña cavitacion central, además de tenue halo en vidrio esmerilado, asociado a engrosamiento septal liso, múltiples otras lesiones pulmonares de similar patron de realce en LSI paramediastinica de 18 mm, segmento superior de lóbulo inferior derecho de 19 mm., LII de 9 mm y LID de 15 mm. Atelectasia de segmento inferior de la língula asociada a oclusión del bronquio segmentario. Atelectasia pasiva de segmentos basales del lóbulo inferior izquierdo con áreas tumefactas que deben corresponder a otras lesiones. Derrame pleural izquierdo leve. Leve engrosamiento bronquial bilateral segmentario y subsegmentario Bandas atelectásicas basales derechas. Adenopatía hiliar izquierda de 10 mm. No hay adenopatías mediastinicas. Corazón de tamaño normal. Secuelas de fractura del quinto y sexto arcos costales anteriores derechos.
Impresión: Masa y nódulos pulmonares bilaterales necróticos, entre los diagnósticos diferenciales está neoplasia diseminada, vasculitis e infección atípica. Atelectasia con oclusión bronquial del segmento lingular inferior. Derrame pleural izquierdo leve.